INFORME DE TC DE TÓRAX
HALLAZGOS: Árbol tráqueo-bronquial principal permeable. Grandes vasos mediastínicos de trayecto y calibre normal. Cateter de quimioterapia con su extremo distal en vena cava superior. Pequeños nodulos pulmonares en el lobulo inferior izquierdo, sin variaciones. No han aparecido nuevos nodulos pulmonares No se observa derrame pleural. No se observa linfonodos mediastínicos aumentados de tamaño. Corazón de tamaño normal.
IMPRESIÓN DIAGNÓSTICA: Pequeños nódulos pulmonares de naturaleza indeterminada, estables en tamaño.